TOMOGRAFÍA COMPUTADA DE TÓRAX
HALLAZGOS: Se logra adecuada representación de tronco de arteria pulmonar y arterias pulmonares principales. Defecto de llene a nivel de la arteria para el segmento basal posterior del lóbulo inferior derecho, compatible con trombosis. Se observa además un pequeño foco de condensación de base pleural en este mismo segmento a nivel del receso costo diafragmático. No se observan otros defectos de llene. El tronco de la arteria pulmonar es de calibre conservado. Mide 30 mm de diámetro. La relación del diámetro del ventrículo derecho - ventrículo izquierdo es menor a 1. Árbol traqueo bronquial principal permeable. Nódulo de 2 mm en el segmento ápico posterior del lóbulo superior izquierdo. Corazón de tamaño normal. Aorta de calibre conservado, con calcificaciones parietales. Se observan calcificaciones en la válvula aórtica y en la coronaria izquierda. No se observan linfonodos mediastínicos aumentados de tamaño. Pequeña hernia hiatal por deslizamiento. Incidentalmente, se observa una lesión focal nodular suprarrenal izquierda de 12 mm de diámetro, no caracterizable en este estudio.
IMPRESIÓN DIAGNÓSTICA: Tromboembolismo pulmonar en la arteria para el segmento basal posterior del lóbulo inferior derecho, asociado a pequeño foco de condensación que pudiera corresponder a una zona de infarto. Pequeño nódulo pulmonar en lóbulo superior izquierdo, de aspecto indeterminado. Ateromatosis calcificada aórtica y coronaria. Lesión focal nodular suprarrenal izquierda, no caracterizable con este estudio. Hernia hiatal por deslizamiento.